Hallazgos:
Ocupación de bronquio del segmento posterior del LSD por imagen nodular de 6mm, sin cambios con estudio previo, resto de árbol traqueo bronquial principal permeable Persisten múltiples nódulos y masas pulmonares bilaterales de menor tamaño que en estudio anterior. Disminución de tamaño de la masa en segmento apical del LSD, medía 50 y actualmente mide 42 mm en el eje axial transverso. Persiste condensación anterior adyacente en el LSD, de menor tamaño. Persiste engrosamiento septal de contorno nodular en ambos pulmones. Disminución del derrame pleural izquierdo con atelectasia parcial del lóbulo inferior. Cambios post-pleurodesis Corazón de tamaño normal. Grandes vasos mediastínicos de trayecto y calibre normales. Adenopatía paratraqueal inferior derecha con disminución de tamaño a 7 mm (previo 12mm). Sin cambios en lesiones óseas líticas. Presencia de cemento a nivel de cuerpos vertebrales dorsales bajos y lumbares altos. No se observan lesiones hepáticas.

Impresión diagnóstica:
Control de Ca. pulmonar metastático con disminución de tamaño de tumor primario y de los nódulos pulmonares metastásicos. Compromiso óseo metastásico sin cambios significativos. Disminución del derrame pleural izquierdo.